Tomografía computada de tórax
Hallazgos: Vía aérea central permeable. Disminución significativa de los focos de condensación subpleurales basales, persistiendo leve retículo en los ápices y aspecto posterior de los segmentos superiores de ambos lóbulos inferiores. Ya no se identifica el pequeño nódulo pulmonar de 3 mm en el segmento basal posterior del lóbulo inferior derecho descrito en examen previo. Cisura accesoria en el lóbulo inferior derecho. No se observa derrame pleural ni pericárdico. Corazón de tamaño normal. Grandes vasos mediastínicos permeables y de calibre normal. Aumento de volumen del tejido glandular tímico en comparación estudio previo, que se extiende hacia región cervical supraclavicular posiblemente por hiperplasia. Leve disminución de tamaño de los linfonodos hiliares y axilares bilaterales prominentes. Pequeño linfonodo paracardíaco derecho de 6 mm, sin cambios. No se observa adenopatías mediastínicas. Esqueleto torácico sin lesiones traumáticas ni infiltrativas.
Impresión: Resolución casi completa de los focos de condensación bilaterales, posiblemente correspondían a neumonía organizada secundaria a drogas. Resolución del pequeño nódulo pulmonar derecho.